TC de tórax

Descripción de hallazgos:
El árbol traqueobronquial principal se observa permeable. Abundantes placas calcificadas en las paredes aórticas. Cámaras cardiacas de tamaño normal. Calcificaciones en arterias coronarias. No se observa compromiso enfisematoso importante ni signos de enfermedad pulmonar intersticial difusa. En el lóbulo inferior izquierdo y en el lóbulo superior derecho se observa algunas densidades centrolobulillares en árbol en brote que pueden representar residuos de focos neumónicos en tratamiento. En ambos campos pulmonares se observa escasas zonas de mayor transparencia y estructuras vasculares de menor calibre que pueden presentar alteraciones secundarias a compromiso de la vía aérea pequeña. Paredes bronquiales discretamente engrosadas.